Informe de TC de tórax

Hallazgos:
Se logra adecuada opacificación de la arteria pulmonar y sus ramas segmentarias. No se observan defectos de llene sugentes de trombos. Arteria pulmonar a nivel de la bifurcación de calibre normal. Cámaras cardiacas de tamaño conservado, con relación de VD -VI meno a 1, sin desviación septal. Grandes vasos mediastínicos de trayecto y calibre normales. Placas ateromatosas, algunas calcificadas en arco aórtico y aorta descendente. Calcificación de arterias coronarias. Árbol traqueo bronquial principal permeable. Pulmones adecuadamente insuflados, sin imágenes de condensación ni nódulos. No se observa derrame pleural ni neumotórax. Corazón de tamaño normal. Leve derrame pericárdico. No se observan linfonodos mediastínicos aumentados de tamaño. Esqueleto torácico sin alteraciones.

Impresión:
Examen negativo para tromboembolismo pulmonar. Ateromatosis aórtica y de arterias coronarias. Leve derrame pericárdico.